Hallazgos: Traquea y bronquios principales permeables, de calibre conservado. Pulmones adecuadamente insuflados. No se observan focos de condensación. Nódulo de 2 mm en el LSD. Vasos mediastínicos de calibre conservado. La arteria pulmonar mide 25 mm, la aorta ascendente 27 mm y la descendente 18 mm. No se observan linfonodos mediastínicos, hiliares ni parietales aumentados de tamaño. Pleura y pericardio sin alteraciones. Corazón de tamaño normal. Estructura ósea sin alteraciones.
Impresión: Pequeño nódulo pulmonar del LSD.